Tomografía computada de tórax

Hallazgos:
El examen confirma engrosamiento circunferencial de aspecto tumoral del esófago en sus tercios medio y distal, comprometiendo una longitud aproximada de 7,6 cm en eje longitudinal, con escasa delimitación con respecto al tejido adiposo periesofágico a este nivel, lo que puede indicar invasión, no se demuestra compromiso de la aurícula izquierda ni de la aorta, a la cual la masa contacta en aproximadamente 60°. No hay compromiso de la union gastroesofágica. No observo adenopatias sospechosas. Linfonodos calcificados paratraqueles inferiores y subcarinales. No observo nódulos pulmonares sospechosos ni signos de linfangitis. Calcificaciones finas en el arco aórtico

Impresión:
Signos compatibles con una neoplasia primaria esofágica. No observo signos de diseminación torácica.